Tomografía computada de tórax
Descripción de hallazgos: Árbol tráqueo-bronquial principal permeable. Grandes vasos mediastínicos de trayecto y calibre normal. Tronco de arteria pulmonar de calibre normal, mide 28mm. Pulmones bien insuflados, sin imágenes de condensación. Nódulo del segmento apicoposterior izquierdo del LSI y nódulos paracisurales del segmento superior del LII, menores de 3mm, sin cambios respecto a examen previo. No se observa derrame pleural. No se observa linfonodos mediastínicos aumentados de tamaño. Corazón de tamaño normal.
Impresión: Pequeños nodulos pulmonares de naturaleza indeterminada, estables en tamaño.